TC de tórax

Hallazgos:
Se obtiene adecuado contraste a nivel de arteria pulmonar. No se observan defectos de llene endoluminales compatibles con trombos. Existe una dilatación de la rama derecha de la arteria pulmonar de hasta 31 mm de diámetro. La relación entre el diámetro del ventrículo derecho y el ventrículo izquierdo es menor a 1. Aorta torácica de calibre conservado con algunas calcificaciones parietales. No se observa derrame pleural ni neumotórax. Gran hernia hiatal. Condensación basal derecha, asociada a imágenes de arbol en brote.

Impresión diagnóstica:
Examen negativo para tromboembolismo pulmonar actual. Condensación basal derecha. Signos de hiper tensión pulmonar. Ateromatosis calcica aortica. Hernia hiatal.